Informe de TC de tórax
Descripción de hallazgos: Tráquea y bronquios fuentes permeables, de trayecto normal. En el lóbulo inferior derecho se identifican bronquiectasias quísticas asociadas a engrosamiento de pared bronquial, impactación mucosa y atelectasias subsegmentarias. Bandas atelectásicas basales bilaterales. No se observa condensación, derrame pleural ni neumotórax. No se identifican linfonodos mediastínicos mayores de 10 mm. Corazón de tamaño aumentado, a expensas de dilatación de ambas aurículas. Tronco de la arteria pulmonar de calibre normal, mide 28 mm. Aorta de trayecto tortuoso, de calibre normal. Extensa ateromatosis, con algunas placas calcificadas, el arco aórtico y la aorta descendente presentan superficie irregular. En la aorta descendente proximal destaca una placa hipodensa, irregular y ulcerada, también una ulcerada posterolateral izquierda en la aorta descendente abdominal infrarrenal. Leve dilatación de arteria bronquial desde el arco aórtico hacia el hilio del lóbulo inferior derecho. Vena yugular interna derecha elongada y tortuosa. Esqueleto torácico sin lesiones óseas destructivas. Discopatía degenerativa de columna vertebral. Hernia hiatal con ascenso del fondo y parte del cuerpo gástrico al tórax. Dilatación de la aorta infrarrenal hasta 28 mm, con trombo hipodenso mural.
Impresión: Bronquiectasias en el lóbulo inferior derecho. Cardiomegalia, a expensas de las aurículas. Ateroesclerosis aórtica severa con placas ulceradas y aneurisma de la aorta infrarrenal. Gran hernia hiatal.